TC de tórax
Hallazgos: Árbol tráqueo-bronquial principal permeable. Atelectasia de segmento apicoposterior de LSI. Bronquiectasias centrales en el segmento apical del LSD, segmento superior del LID, segmento anterior y apicoposterior del LSI y segmento superior del LII. En relación a estas bronquiectasias se observa impactación mucosa de algunos bronquios subsegmentarios, densidades nodulares centrolobulillares con morfología en árbol en brote y algunos focos de condensación lobulillares. Además se identifica varias imágenes nodulares no mayores de 3 a 4 mm de diámetro cuya naturaleza no es posible precisar, aunque probablemente corresponden a impactación de vía aérea pequeña. Ambos pulmones presentan áreas de atenuación en mosaico que coinciden con zonas de atropamiento aéreo en los cortes en espiración, compatible con enfermedad de la vía aérea pequeña (bronquiolitis constrictiva). Grandes vasos mediastínicos de trayecto y calibre normal. Tronco de arteria pulmonar mide 26 mm. Corazón de tamaño normal. No se observa derrame pleural. No se observa linfonodos mediastínicos aumentados de tamaño.
Impresión: Atelectasia cicatricial del segmento apico posterior de LSI. Bronquiectasias bilaterales, con signos de sobreinfección. Signos sugerentes de enfermedad de la vía aérea pequeña.